Tomografía computada de tórax
Descripción de hallazgos: Vía aérea central permeable. Numerosos nódulos pulmonares sólidos bilaterales, algunos cavitados. La mayoría ha experimentado disminución de tamaño en rango de 1 a 2 mm y en muchos ha desaparecido el componente cavitario. El de mayor tamaño en el segmento posterior del lóbulo superior izquierdo, que medía 17 mm actualmente mide 15 y que, en comparación con examen previo, la mayoría ha disminuido de tamaño. No se identifica lesiones nuevas Linfonodos periesofágicos de hasta 10 mm . Engrosamiento parietal neoplásico de esófago distal y región cardial, con endoprótesis con extremo distal en cámara gástrica y dilatación hacia proximal. No se observa migración de la prótesis. Grandes vasos mediastínicos de trayecto y calibre normales. Corazón de tamaño normal. No se observa derrame pericárdico. Calcificaciones de arterias coronarias y en planos valvulares mitral y aórtico. Glándula tiroides aumentada de tamaño con nódulos hipodensos, algunos de ellos con calcificaciones difusas. Aumento de tamaño de la glándula tiroides, con algunos nódulos hipodensos parcialmente calcificados. Fracturas costales derechas de aspecto antiguo.
Impresión: Nódulos pulmonares bilaterales compatibles con implantes secundarios, de menor tamaño respecto a examen previo. Engrosamiento parietal neoplásico gástrico y de esófago distal, con adenopatías regionales y endoprótesis bien situada. Bocio nodular. ONES TARGET Nº Órgano Subsitio Medidas (mm) 1 pulmon Lsi seg anterior 6 2 pulmon Lsi seg apicoposterior 15 3 mediastino periesofagico 10 Sumatoria Total 31 LESIONES NO TARGET Nº Órgano Subsitio 1 Pulmon nodulos bilaterales Presente LESIONES NUEVAS NºÓrganoSubsitio 1 NO Se realizan modificaciones a informe original para dar cumplimiento a protocolo según RECIST 1.1